Tomografía computada de tórax

Hallazgos:
Árbol traqueobronquial principal permeable. Foco de condensación en el segmento superior del lóbulo inferior derecho. Opacidades en vidrio esmerilado bilaterales parcheadas, con pequeños ocos condensantes periféricos en el lóbulo superior derecho y en los segmentos basales del lóbulo inferior izquierdo. En algunas areas se asocia a signos de organización o fibrosis (bronquiolectasias por tracción). Enfisema paraseptal bilateral leve y enfisema centrolobulillar a izquierda leve. No se observa derrame pleural. Arterias carótidas interna de trayecto tortuoso. Aorta de calibre normal, con extensa ateromatosis cálcica y no cálcica, con placas ulceradas en la aorta torácica descendente. Tronco de la arteria pulmonar mide 29 mm, con relación aorta ascendente, arteria pulmonar menor a 1. Corazón de tamaño normal, sin derrame pericárdico. No se observan linfonodos mediastínicos o hiliares mayores a 10 mm. Nódulo tiroideo izquierdo de 4 mm. Quistes renales bilaterales, de hasta 62 mm, de aspecto simple. Dos nódulos de mayor densidad renales, 26 mm a derecha y 19 mm a izquierda. Adenopatía parcialmente calcificada de 13 mm en el hilio hepático. Sin lesiones óseas de aspecto agresivo.

Impresión diagnóstica:
Foco de condensación en el LID compatible con neumonia. El componente en vidrio esmerilado asociado puede ser parte del cuadro infeccioso o patología intersticial de base. Enfisema paraseptal y centrolobulillar leve. Extensa ateromatosis aórtica, con placas de aspecto vulnerable. Bocio nodular. Dos nódulos renales bilateral de mayor densidad que se sugiere estudiar en forma dirigida.